Informe de TC de tórax
Hallazgos: Tráquea y vía aérea central permeable. No se demostró bronquiectasias. El parénquima pulmonar es de volumen y arquitectura normal, sin signos de enfermedad intersticial. Leve enfisema centro lobulillar heterogéneo de predominio en lóbulos superiores, que no ha variado significativamente respecto a control previo. No se demostró nódulos pulmonares mayores de 3 mm. Finas bandas atelectásicas a nivel de lóbulo medio y língula. No observo adenopatías mediastínicas hiliares ni supraclaviculares. Persiste nódulo suprarrenal izquierdo, sin cambios. Corazón y vasos del mediastino de calibre y trayecto normal. Finas calcificaciones del arco aórtico y arteria coronaria derecha.
Impresión diagnóstica: Leve enfisema pulmonar, estable. Discreta ateromatosis aorto coronaria. Adenoma suprarenal izquierdo estable.